Informe de TC de tórax

Antecedentes clínicos:
Obs enfermedad pulmonar difusa.

Descripción de hallazgos:
Tráquea y bronquios permeables. Leve aumento de atenuación en vidrio esmerilado y opacidades lineales periféricas de predominio basal, sin hallazgos sugerentes de fibrosis. Ha aparecido una opacidad en vidrio esmerilado en el lóbulo superior izquierdo peribronquial y periféricas. No se observan focos de condensación ni nódulos mayores de 5 mm. Superficies pleurales normales. Aorta torácica y arteria pulmonar de calibre conservado. Placas de calcio en la pared aórtica y en arterias coronarias. Corazón de tamaño normal. Leve derrame pericárdico. Linfonodos hiliares y mediastínicos menores de 10 mm. Esófago de pared levemente engrosada en forma concéntrica en su región distal, sin estenosis. Estructura ósea sin lesiones. Quistes hepáticos y quiste renal izquierdo parcialmente visualizado.

Impresión diagnóstica:
Opacidades vidrio esmerilado y retículo basal bilateral inespecífico, que podría estar en contexto de enfermedad intersticial inicial. Aparición de un foco de vidrio esmerilado en el lóbulo superior izquierdo de aspecto inflamatorio. Leve derrame pericárdico. Aterosclerosis aórtica y coronaria. Leve engrosamiento de la pared esofágica distal.